Tomografía computada de tórax

Descripción de hallazgos:
Vía aérea principal permeable. No se observan imágenes de nódulos pulmonares, condensación ni derrame pleural. Superficies pleurales y pericárdica sin alteraciones. Corazón de tamaño normal. Grandes vasos mediastínicos de calibre y trayectos normales. No se observan linfonodos mediatinicos mayores a 10 mm. Ganglio con transformación quistica en axila izquierda de 14 mm que no ha variado. Esqueleto torácico sin alteraciones.

Impresión:
Examen sin evidencias de diseminación.